Hallazgos: Traquea y bronquios principales permeables Opacidades nodulares centro lobulillares, algunas con patrón en árbol en brote, predominante en lóbulos superiores y medio, asociados a focos de condensación lobulillar e impactación mucosa de bronquios subsegmentarios. Bronquiectasias cilíndricas en lóbulo medio y lingula. Lesiones nodulares parcialmente calcificadas y de bordes irregulares en el segmento apicosposterior del lóbulo superior derecho con bronquiectasias por tracción en su espesor, de aspecto cicatricial Corazón de tamaño normal. Pericardio sin alteraciones. Grandes vasos mediastínicos de calibre conservado. El tronco de la arteria pulmonar mide 23 mm. No se identifica linfonodos mediastínicos aumentados de tamaño. Esqueleto óseo sin alteraciones.
Impresión diagnóstica: Hallazgos compatible con bronquiolitis infecciosa, asociada a opacidades en relleno alveolar parchadas bilaterales